Hallazgos: Árbol traqueo-bronquial principal permeable. Pulmones adecuadamente insuflados. Engrosamiento peribroncovascular y focos de condensación en los lóbulos inferior derecho e inferior izquierdo. Atelectasia subsegmentaria en el lóbulo medio. Pequeño nódulo de 6 mm en el segmento posterior de lóbulo superior derecho (imagen 155). Leve derrame pleural bilateral mayor a izquierda. Pericardio sin alteraciones. Corazón de tamaño normal. Grandes vasos mediastínicos de calibre normales. Como variante anatómica destacada el origen de la arteria subclavia derecha de forma directa del arco aórtico, para luego continuar un trayecto retroesofágico hacia la derecha. Conglomerado de adenopatías paratraqueales inferiores izquierdas, de hasta 10 mm en el eje menor. Esqueleto torácico sin lesiones traumáticas ni infiltrativas evidentes.
Impresión: Focos de condensación asociados a engrosamiento peribroncovascular en ambos lóbulos inferiores, de probable origen infeccioso. Leve derrame pleural bilateral mayor la izquierda. Adenopatías paratraqueales inferiores izquierdas.